Tomografía computada de tórax

Antecedentes clínicos de osteosarcoma de húmero izquierdo en control. Se dispone tomografía computada previa del 14 de diciembre del 2017 para comparar. Hallazgos. Tráquea y bronquios de calibre normal, permeable. No se identifican lesiones nodulares pulmonares ni áreas de condensación. No hay evidencias de derrame pleural. Corazón de tamaño y configuración normales. Arteria pulmonar de calibre normal. Leve dilatación de la aorta torácica ascendente. Cayado aórtico y aorta descendente de calibres conservados. No hay evidencias de hematomas murales ni flaps de disección, sin variación respecto del estudio previo. Vena cava superior permeable con catéter de quimioterapia en su interior. Troncos vasculares supraaórticos de calibres normales. No se han agregado adenopatías en el mediastino. Nódulos tiroideos derechos de hasta 6 mm, sin cambios. Pared del tórax sin lesiones. Prótesis humeral proximal izquierda No se han agregado lesiones óseas destructivas.

Impresión:
Control osteosarcoma humero izquierdo operado. Examen sin evidencia diseminación al tórax por su enfermedad de base. Dilatación de aorta ascendente. No hay variación respecto del control previo del 2017.